Tomografía computada de tórax
Descripción de hallazgos: Tráquea y bronquios principales permeables. Pulmones poco insuflados, presenta condensación atelectásica de ambos lóbulos inferiores, que la izquierda no ha variado, a derecha ha aumentado. El foco de condensación periférico de ubicación anterior en el LSI ha disminuido de densidad. Se han hecho evidentes opacidades para cisurales en ambos lóbulos superiores que podrían ser hipo ventilatorias. El derrame pleural derecho ha aumentado el izquierdo ha permanecido estable y es de moderada cuantía. Persiste imagen de bocio nodular de predominio en LTI, parcialmente intratorácico. Sonda enteral por esófago torácico, con extremo distal a nivel gástrico. Corazón aumentado de tamaño calcificación severa del plano de la válvula mitral. Resto sin cambios.
Impresión diagnóstica: Persistencia de condensación atelectásica de ambos inferiores, con aumento de esta a derecha en el contexto de un incremento del derrame pleural derecho. Resolución del foco de condensación parcial del segmento anterior de LSI, aparición de opacidades paracisurales. Signos de valvulopatía mitral con calcificación severa de su anillo. Cardiomegalia.